Descripción de hallazgos:
Examen técnicamente adecuado, con buena opacificación de la arteria pulmonar y sus ramas. No se observan defectos de llene en el árbol arterial pulmonar compatibles con trombos. Tronco de la arteria pulmonar de 27 mm de diámetro. Cámaras cardiacas de tamaño conservado, con relación VD/VI < 1. Grandes vasos mediastínicos de trayecto y calibre conservado. Calcificaciones parietales aórticas. No se observan linfonodos mediastínicos aumentados de tamaño. Atelectasia plana basal izquierda Derrame pleural moderado a derecha y leve a izquierda. Atelectasias bilaterales en los segmentos basales en relación al derrame, mayor a derecha. Árbol traqueo-bronquial principal permeable. Ascenso del hemidiafragma derecho. Esqueleto torácico sin lesiones traumáticas ni infiltrativas.

Impresión diagnóstica:
Examen sin evidencias de tromboembolismo pulmonar. Derrame pleural bilateral mayor a derecha con atelectasias bibasales. Ateromatosis aórtica.